Hallazgos: Vía aérea principal permeable, con leve engrosamiento de las paredes bronquiales bilateral. No se observan focos de condensación. Nódulos paracisurales derechos de hasta 6 mm. Nódulo de 4 mm en segmento medial del lóbulo medio (imagen 81). Pequeño nódulo de 2 mm en segmento lateral del lóbulo medio (imagen 80). Nódulo de 4 mm en segmento basal anterior del lóbulo inferior derecho (imagen 92). Nódulo de 9 mm en segmento basal anteromedial del lóbulo inferior izquierdo (imagen 120). No se observa derrame pleural. Grandes vasos mediastínicos de trayecto y calibre conservados, con algunas calcificaciones parietales en la aorta. Corazón de tamaño normal. Calcificaciones en plano valvular aórtico y arterias coronarias. Linfonodos mediastínicos de tamaño normal. Pequeñas hernias diafragmáticas posteriores con contenido adiposo. Esqueleto torácico sin lesiones destructivas. Imagen hipodensa en el 9no arco costal posterior izquierdo, posiblemente secuela traumática. Calcificaciones renales bilaterales, la mayor a izquierda de 5 mm, posiblemente nefrolitiasis. Engrosamiento de las astas de la glándula suprarrenal izquierda hasta 10 mm.
Impresión: Nódulos pulmonares bilaterales de naturaleza indeterminada. Ateromatosis cálcica aortocoronaria.